INFORME DE TC DE TÓRAX
ANTECEDENTES: Dolor abdominal en estudio. Síndrome intestino corto y yeyunostomía de alto débito.
HALLAZGOS: Tráquea y bronquios permeables. Parénquima: Opacidades de relleno alveolar y en vidrio esmerilado bilaterales de distribución parcheada, mayor en la región media y superior. Leve engrosamiento septal. Pleura: Derrame pleural bilateral mayor derecha sin signos de tabicación o engrosamiento de la pleura. Atelectasia pasiva del parénquima pulmonar adyacente. Aorta torácica y arteria pulmonar de calibre conservado. Vía venosa en vena cava superior. Corazón normal. Adenopatías mediastínicas en todos los compartimentos, homogéneas y bien delimitadas, de hasta 15 mm de diámetro en el eje menor. Esófago de grosor normal. Sonda enteral. Estructura ósea: Sin lesiones. Pared torácica: Sin hallazgos significativos.
IMPRESIÓN: Opacidades de relleno alveolar bilaterales, posiblemente en contexto inflamatorio-infeccioso. Derrame pleural bilateral moderado. Adenopatías mediastínicas.